TC DE TÓRAX

DESCRIPCIÓN DE HALLAZGOS:
Examen técnicamente adecuado, con buena opacificación de la arteria pulmonar y sus ramas. Defectos de llene de la arteria para el segmento superior del lóbulo inferior derecho, para los segmentos medial y lateral del lóbulo medio y para la língula. Tronco de la arteria pulmonar aumentado de diámetro, mide 37 mm. Cardiomegalia, con aumento de tamaño de cavidades derechas, con relación VD/VI menor a 1. Grandes vasos mediastínicos de trayecto conservado. Ateromatosis cálcica aórtica y de vasos supraaórticos. Catéter venoso central subclavio derecho con extremo distal en aurícula derecha. Lesión hipodensa de aspecto quístico paratraqueal inferior derecha, mide 36 mm. No se observan linfonodos mediastínicos aumentados de tamaño. Mínimo derrame pleural derecho. Pericardio sin alteraciones. Hernias diafragmáticas posteriores bilaterales con contenido adiposo y extensa hernia hiatal por deslizamiento que contiene casi completamente la cámara gástrica. Árbol traqueo-bronquial principal permeable. Tubo traqueal con extremo distal a 5.2 cm de la carina. Atelectasias parciales de los segmentos basales de ambos pulmones. Patrón en mosaico de perfusión que puede estar en contexto de hipertensión pulmonar. Esqueleto torácico sin lesiones traumáticas ni infiltrativas evidentes. cambios degenerativos de columna dorsal.

IMPRESIÓN:
Tromboembolismo pulmonar multisegmentario, con signos de hipertensión pulmonar. Lesión quística en el mediastino medio, considerar dentro de los diagnósticos diferenciales un quiste de duplicación entérico. Cardiomegalia a expensas de cavidades derechas. Atelectasias bibasales. Ateromatosis aórtica y de vasos supraaórticos. Hernias diafragmáticas posteriores bilaterales con hernia hiatal gigante.